Informe de TC de tórax

Descripción de hallazgos:
Vía aérea principal permeable. Múltiples nódulos y masas pulmonares bilaterales sólidas, varias de ellas confluentes, la mayoría de centro hipodenso de aspecto necrótico, que han aumentado de tamaño respecto a estudio previo. No se observa derrame pleural. Grandes vasos mediastínicos de calibre y trayecto conservados. Corazón de tamaño normal. Linfonodos mediastínicos de tamaño normal.

Impresión diagnóstica:
Masas y nódulos pulmonares bilaterales compatibles con implantes secundarios, de mayor tamaño que en estudio previo.